INFORME DE TC DE TÓRAX
HALLAZGOS: Examen técnicamente adecuado, con buena opacificación de la arteria pulmonar y sus ramas. No se observa defectos de llene sugerentes de trombos. Tronco de la arteria pulmonar mide 25 mm. Cámaras cardíacas de tamaño conservado, con relación VD/VI < a 1. No se observa derrame pericárdico. Grandes vasos mediastínicos de trayecto y calibre normal. No se observa adenopatías mediastínicas. Superficies pleurales sin alteraciones. Vía aérea central permeable. No se observa focos de condensación ni nódulos sospechosos. Pequeños granulomas calcificados, benignos. Nódulo subpleurales menores de 5 mm a derecho, con características de linfonodos intrapulmonares (imágenes 190 y 210). Tenue vidrio esmerilado subpleural en lóbulos inferiores de aspecto hipoventilatorio. No se observa lesiones óseas de aspecto agresivo. Algunos divertículos en porciones visibles de colon descendente no complicados.
IMPRESIÓN: Sin evidencia de tromboembolismo pulmonar. Divertículos de colon no complicados.